Descripción de hallazgos: Árbol traqueo-bronquial principal permeable. No se identifica imágenes de condensación. Nódulo pulmonar de 2 mm en el segmento apicoposterior del LSI (imagen 58), sin cambios. No han aparecido nuevos nódulos. Bandas atelectásicas en língula y basales derechas. Superficies pleurales y pericardio sin alteraciones. Corazón de tamaño normal. Grandes vasos mediastínicos de trayecto y calibre normales. Han aparecido adenopatías paraesofágica inferior derecha y paraaórtica izquierda de 9 y 10 mm, respectivamente. Esqueleto torácico sin lesiones traumáticas ni infiltrativas evidentes. Engrosamiento parietal concéntrico del esófago distal, con extensión a la unión gastroesofágica y curvatura menor del estómago, concordante con diagnóstico de referencia.
Impresión diagnóstica: Aparición de adenopatías mediastínicas. Pequeño nódulo pulmonar en el lóbulo superior izquierdo, sin cambios.